TC de tórax

Descripción de hallazgos:
Árbol traqueo-bronquial principal permeable. Múltiples nódulos pulmonares bilaterales, actualmente el de mayor tamaño en LSI (imagen 125) mide 10 mm, la mayoría de ellos sin cambios respecto a estudio previo. Un nódulo del lóbulo superior derecho que medía 2,5 mm actualmente mide 3,6 mm (imagen 88) y otro en el lóbulo superior izquierdo que medía 4 mm mide 6 mm. (Imagen 126) Superficies pleurales y pericardio sin alteraciones. Corazón de tamaño normal. Grandes vasos mediastínicos de trayecto y calibre normales. No se observan linfonodos mediastínicos aumentados de tamaño. Esqueleto torácico sin lesiones traumáticas ni infiltrativas evidentes. Reservorio de quimioterapia con extremo distal en vena cava superior.

Impresión diagnóstica:
Nódulos pulmonares estables, excepto dos de ellos que presentan un leve mayor tamaño que en el control anterior.